Hallazgos: Árbol traqueo-bronquial principal permeable. Tubo traqueal en posición baja, con extremo distal a 16 mm de la carina. Engrosamiento del intersticio axial y septal liso bilateral asociado a aumento de la densidad del parénquima, con algunas opacidades nodulares mal definidas en los lóbulos superiores. Atelectasia completa del lóbulo inferior izquierdo. Condensación y atelectasia parcial del lóbulo inferior derecho y del lóbulo medio. Leve derrame pleural loculado a derecha. Tubo de drenaje pleural que ingresa por el cuarto espacio intercostal derecho con extremo distal en la base derecha. Moderado derrame pleural izquierdo, sin signos de loculación. No se observa derrame pericárdico. Corazón de tamaño normal. Calcificación de arterias coronarias. Aumento de calibre del tronco arteria pulmonar, mide 34 mm. Ateromatosis cálcica aórtica. No se observa linfonodos mediastínicos aumentados de tamaño. Catéter venoso yugular derecho y subclavio izquierdo con extremos distales en vena cava superior. Reservorio de quimioterapia en la región pectoral derecha con extremo distal en aurícula derecha. Enfisema de partes blandas de la pared torácica derecha, con líquido laminar en la región pectoral derecha. Signos de edema del tejido adiposo subcutáneo de la pared torácica. Nódulo con densidad tejido adiposo bien delimitado en relación al músculo subescapular derecho.
Impresión: Derrame pleural bilateral, loculado a derecha. Signos de edema pulmonar. Condensación y atelectasia de lóbulo medio y lóbulo inferior derecho. Atelectasia lobar inferior izquierda. Ateromatosis aorto-coronaria. Enfisema de partes blandas de la pared torácica derecha. Lesión de estirpe lipomatosa subescapular derecha, posiblemente lipoma.